TC de tórax

Hallazgos:
Árbol traqueo-bronquial principal permeable. Secreciones en el lumen de la tráquea y los bronquios principales. Aumento de tamaño de la masa pulmonar del lóbulo superior izquierdo, con epicentro en su segmento apicoposterior, la cual se extiende al segmento superior del lóbulo inferior izquierdo. Mide 100 x 80 mm aproximadamente en sus diámetros mayores (previamente 85 x 50 mm en los mismos diámetros), presenta realce heterogéneo. Hacia lateral se extiende hasta la musculatura intercostal profunda de la pared torácica y también contacta la cisura menor; hacia medial invade el hilio izquierdo rodeando al bronquio principal sin estenosarlo significativamente, pero amputando el bronquio y vasos del lóbulo superior. Además, contacta el arco aórtico y aorta descendente, con un fino plano de clivaje, envuelve la arteria pulmonar izquierda y comprime la orejuela izquierda. Mayor engrosamiento septal liso del lóbulo superior izquierdo y nódulos satélite a la masa. Pequeños nódulos calcificados bilaterales, de predominio en el LSD, sin cambios. Extenso enfisema pulmonar centrolobulillar confluente y paraseptal sustancial. Aparición de múltiples lesiones nódulos en la pleural parietal e intercostales paravertebrales a izquierda, de realce heterogéneo similar a la masa principal, la mayor de ellas de 16 mm ubicada en el cuarto espacio intercostal anterior. No se identifica neumotórax. Mínimo derrame pleural izquierdo. Corazón con leve dilatación de cavidades derechas. Calcificaciones del plano valvular aórtico y de arterias coronarias. Superficie pericárdica sin alteraciones. Grandes vasos mediastínicos de trayecto y calibre normales. Ateromatosis parcialmente calcificada de la aorta y vasos supraaórticos. Catéter venoso central periférico derecho con extremo distal en unión cavo-atrial. No se observan linfonodos mayores de 10 mm. Lesiones escleróticas en el tercio medio del cuerpo esternal, en los cuerpos vertebrales de T8 y T11, y en el arco costal anterior de la 4ta costilla derecha. Lesión mixta expansiva de la cabeza de la 1ra costilla derecha. Secuelas de fracturas en arcos costales posteriores 5º, 6º y 7º izquierdos y dearcos anteriores bilaterales, la del cuarto todo arco anterior izquierdo con signos de consolidación en evolución. Mínimo acuñamiento anterior de L1. Tiroides con nódulos hipodensos y calcificación en el lóbulo derecho, sin cambios.

Impresión diagnóstica:
Aumento de tamaño de la masa pulmonar izquierda de aspecto neoplásico, según lo descrito. Mayor engrosamiento septal izquierdo que puede corresponder a edema o linfangitis carcinomatosa. Aparición de múltiples nódulos pleurales y paravertebrales izquierdos y lesiones escleróticas del esqueleto torácico, de aspecto metastásico. Mínimo derrame pleural izquierdo. Resto del estudio sin cambios significativos.